HALLAZGOS:
Se compara con tomografía computada previa. El derrame pleural izquierdo ha aumentado discretamente. Persiste la condensación global y atelectasia del lóbulo inferior izquierdo. Se ha sumado pequeño foco de condensación en el segmento lingular inferior. A derecha se observa también discreto aumento del derrame pleural derecho, con pequeño lóculo basal y lateral. Se ha retirado el drenaje pleural de ese lado. Tráquea permeable. Tapón mucoso en bronquio del lóbulo inferior izquierdo. Catéter subclavio yugular derecho con su extremo distal en vena cava superior. Resto sin cambios significativos.